Hallazgos:
Árbol traqueo-bronquial principal permeable. Múltiples lesiones nodulares pulmonares de distribución aleatoria compatible con metástasis, de mayor número y tamaño respecto a examen previo, p.ej., la lesión de mayor tamaño del lóbulo inferior izquierdo aumentó de 27 a 36 mm. Grandes vasos mediastínicos son de trayecto y calibre normales. Disminución de calibre de la vena yugular interna izquierda, con aspecto de trombosis crónica. No se observa derrame pleural ni pericárdico. Corazón de tamaño normal. Pequeños linfonodos peri-esofágicos, de hasta 6 mm. No se observa adenopatías Foco de enostosis en el cuerpo vertebral de T6, no se observa lesiones óseas destructivas. Catéter con reservorio con extremo distal en vena cava superior. Nódulo tiroideo hipodenso ístmico de 20 mm. Pequeña hernia hiatal por deslizamiento.

Impresión:
Progresión del compromiso secundario pulmonar. Nódulo tiroideo.